TC DE TÓRAX

DESCRIPCIÓN DE HALLAZGOS:
Arbol traqueobronquial principal permeable. Estructuras vasculares mediastínicas sin alteraciones. Cámaras cardíacas de tamaño normal. No se identifican nódulos pulmonares. No se observa derrame pleural.

IMPRESIÓN:
Examen sin hallazgos sugerentes de diseminación intratorácica de su enfermedad de base.